Descripción de hallazgos:
Examen técnicamente adecuado, con buena opacificación de la arteria pulmonar y sus ramas. No se observan defectos de llene en el árbol arterial pulmonar compatibles con trombos. Tronco de la arteria pulmonar de 25 mm de diámetro. Cámaras cardiacas de tamaño conservado, con relación VD/VI < 1. Mínima cantidad de líquido pericárdico, con un espesor de hasta 5 mm. Adyacente al ápex cardíaco, en su aspecto lateral izquierdo, se identifica aumento de atenuación del tejido adiposo, con un área central hipodensa bien delimitada. Grandes vasos mediastínicos sin alteraciones. No se observan linfonodos mediastínicos aumentados de tamaño. Leve derrame pleural izquierdo, asociado a atelectasias subsegmentarias bibasales significativamente mayor a izquierda y de la língula y tenue vidrio esmerilado. Árbol traqueo-bronquial principal permeable. No se observan focos de condensación categóricos ni nódulos pulmonares sospechosos. No se identifican lesiones de aspecto agresivo en el esqueleto torácico. Hemangioma del cuerpo vertebral de T11. Aumento difuso de la glándula tiroides, con nódulo hipodenso de 28 mm en la unión del istmo y lóbulo izquierdo, insinuándose al mediastino superior. Esteatosis hepática. Cálculo calcificado de 9 mm en la vesícula.

Impresión diagnóstica:
Examen sin evidencias de tromboembolismo pulmonar. Imagen sugerente de foco de necrosis grasa epipericárdica y mínimo derrame pericárdico. Leve derrame pleural izquierdo, con atelectasias subsegmentarias. Bocio nodular. Esteatosis hepática. Colecistolitiasis.